TC de tórax
Hallazgos: Árbol traqueo-bronquial principal permeable. Han aparecido al menos tres tenues focos de vidrio esmerilado en la periferia del LID, uno de ellos de morfología redondeada. No se observa condensaciones. Estabilidad de tamaño y forma de los nódulos pulmonares periféricos subsólidos de 4 mm en el segmento apical del LSD (imagen 90) y apicoposterior del LSI (imagen 79). Nódulo pulmonar solido periférico de 6 mm en el segmento inferior de la língula (imagen 248). No han aparecido nuevos nódulos. Superficies pleurales y pericardio sin alteraciones. Leve dilatación de la AI. Grandes vasos mediastínicos de trayecto y calibre normales. Han aparecido adenopatías mediastinicas paratraqueales superiores derechas y paratraqueales inferiores bilaterales de hasta 12 mm, subcarinales de hasta 13 mm. Estabilidad de la adenopatía paracardiaca derecha de 5 mm y de la cadena mamaria interna derecha de 5 mm. Esqueleto torácico sin evidencia de lesión ósea traumatíca o destructivas. Reservorio de quimioterapia sobre el musculo pectoral mayor derecho, con extremo distal de catéter en vena cava superior
Impresión diagnóstica: Hallazgos sugerentes de neumonía por COVID-19. Han aparecido adenopatías mediastínicas paratraqueales y subcarinales. Adenopatía paracardíaca y mamaria interna derecha, estables. Estabilidad en número y tamaño de los nódulos pulmonares. Leve dilatación de la AI. Resto del estudio sin cambios significativos.